Tomografía computada de tórax

Descripción de hallazgos:
Árbol tráqueo-bronquial principal permeable. Grandes vasos mediastínicos de trayecto y calibre normal. Pulmones bien insuflados, sin imágenes de condensación. Granulomas calcificados bilaterales. Nódulo de 6 mm. en el segmento basal lateral del LII, lobulado de contornos bien delimitados. No se observa derrame pleural. No se observa linfonodos mediastínicos aumentados de tamaño. Corazón de tamaño normal.

Impresión diagnóstica:
Nódulo pulmonar basal izquierdo de naturaleza indeterminada. Se sugiere control en 12 meses.